Tomografía computada de tórax
Hallazgos: Tráquea y bronquios permeables, de calibre conservado. En el segmento apical del lóbulo superior derecho persiste un nódulo de 5 mm, sin cambios. No se observan otras imágenes nodulares ni focos de condensación. Superficies pleurales normales, sin derrame. Grandes vasos de trayecto y calibre conservado. Corazón de tamaño normal. Pericardio sin alteraciones. Linfonodos hiliares y mediastínicos de tamaño normal.
Impresión: Nódulo pulmonar sin cambios al comparar con estudio previo.